Hallazgos:
Vía aérea principal permeable. Focos de condensación múltiples en ambos campos pulmonares, de distribución en parche, mayor en los lóbulos inferiores. Derrame pleural bilateral leve, mayor a izquierda. No se observa neumotórax. Grandes vasos mediastínicos de calibre conservado, con placas de ateroma calcificadas parietales aórticas y en troncos supraaórticos. Catéter yugular derecho con extremo en vena cava superior. Corazón de tamaño conservado. Linfonodos mediastínicos de tamaño normal. Sonda enteral con extremo infradiafragmático. Deformidad del 6° arco costal derecho.

Impresión:
Condensaciones multifocales. Derrame pleural bilateral leve mayor a izquierda.